Tomografía computada de tórax
Descripción de hallazgos: Árbol traqueo-bronquial principal permeable. Pulmones adecuadamente insuflados, sin imágenes de condensación. Nódulo solido que mide 18 mm en el segmento medial del lóbulo medio asociado a vaso nutricio de la interlobar derecha, sin cambios significativos con PET julio del 2017. (Imagen 121) Superficies pleurales y pericardio sin alteraciones. Corazón de tamaño normal. Grandes vasos mediastínicos de trayecto y calibre normales. Linfonodo hiliar izquierdo de 10 mm, sin cambios. Esqueleto torácico sin lesiones traumáticas ni infiltrativas evidentes. Foco de enostosis esternal.
Impresión diagnóstica: Nódulo solido del segmento medial del lóbulo medio sin cambios con respecto a PET de julio del 2017. Linfonodo hiliar izquierdo levemente aumentado de tamaño, también sin variaciones.